Hallazgos:
Árbol traqueo-bronquial principal permeable. Pulmones adecuadamente insuflados, sin imágenes de condensación. No se observan nódulos sospechosos. Persiste nódulo de 5 mm con atenuación en vidrio esmerilado, en el segmento apical de lóbulo superior derecho, sin cambios respecto a exámenes previos. Corazón de tamaño normal. Pericardio sin alteraciones. Grandes vasos mediastínicos de trayecto y calibre normales. El tronco de la arteria pulmonar es de calibre normal y mide 21 mm. Ateromatosis aórtica. Origen de la arteria vertebral izquierda en el arco aórtico, como variante anatómica. No se observan linfonodos mediastínicos aumentados de tamaño. Espondilosis dorsal. No se observan lesiones óseas de aspecto agresivo. Tiroidectomía. Mastectomía total izquierda, con prótesis mamaria de reemplazo.

Impresión diagnóstica:
Sin hallazgos sugerentes de diseminación en el tórax. Mastectomía total izquierda. Ateromatosis aórtica.